Informe de TC de tórax
Hallazgos: Moderado a severo derrame pleural derecho y moderado a izquierda, con bordes convexos, paredes engrosadas, y componente intracisural bilateral, de mayor cuantía que en examen previo. Corazón de tamaño normal, con válvula metálica aórtica y calcificaciones en válvula mitral. Pericardio presenta engrosamiento difuso, hasta 4 mm, y finas calcificaciones. Aorta torácica de calibre y trayecto normal, con placas calcificadas parietales y en coronarias. Arteria pulmonar de calibre conservado, su tronco mide 28 mm. Marcapaso en hemitórax superior derecho con los extremos distales de sus electrodos en aurícula y ventrículo derecho respectivamente. Esternotomía con alambres adecuadamente alineados, sin signos de fractura. Linfonodos paratraqueales inferiores izquierdos impresionan medir aproximadamente 10 mm, de mayor tamaño que en examen previo. Tráquea y bronquio izquierdo permeables. En bronquio derecho se observa contenido denso con burbujas en su interior, que impresiona corresponder a secreciones. Pulmones hipoinsuflados. Condensaciones atelectásicas bibasales. No se observan nódulos en el parénquima restante. Esqueleto torácico sin lesiones traumáticas ni infiltrativas evidentes. Líquido libre perihepático.
Impresión: Engrosamiento y calcificación parcial del pericardio, que plantean pericarditis constrictiva. Derrame pleural bilateral encapsulado, de mayor cuantía que en examen previo. Condensaciones atelectásicas bibasales secundarias. Linfonodos mediastínicos de mayor tamaño que en examen previo. Ateromatosis aorto-coronaria.